Informe de TC de tórax
Descripción de hallazgos: Examen técnicamente adecuado, con leve menor atenuación respecto del valor óptimo esperable para la arteria pulmonar y sus ramas (211 UH). Se observan defectos de llene en ambas ramas principales pulmonares, las cuales son se ubicación central y distienden el vaso, compatibles con trombos agudos. Además se observan los mismo defectos de llene en todas las ramas lobares y segmentarias de ambos campos pulmonares. Tronco de la arteria pulmonar de calibre aumentado, mide 30 mm de diámetro. Cámaras cardiacas de tamaño conservado, con relación VD/VI > 1 y desplazamiento del septum interventricular. Grandes vasos mediastínicos sin alteraciones. No se observan linfonodos mediastínicos aumentados de tamaño. Superficies pleurales y pericardio sin alteraciones. Árbol traqueo-bronquial principal permeable. Pulmones adecuadamente insuflados, sin imágenes de condensación ni nódulos mayores a 4 mm. Esqueleto torácico sin lesiones traumáticas ni infiltrativas evidentes. Esteatosis hepática difusa.
Impresión diagnóstica: Tromboembolismo pulmonar agudo, con compromiso de ramas principales de arteria pulmonar y multisegmentarias, con signos de sobrecarga de cavidades derechas. Aumento del diámetro de la arteria pulmonar, sugerente de hipertensión pulmonar. Esteatosis hepática difusa.